Tomografía computada de tórax

Descripción de hallazgos:
Persiste ascenso del hemidiafragma derecho. Leve progresión del compromiso fibrótico peribroncovascular y periférico con incremento de tamaño y número de las bronquiectasias y bronquiolectasias por tracción y del engrosamiento septal. Moderada progresión del vidrio esmerilado peribroncovascular bilateral, especialmente en el pulmón izquierdo. Áreas de panal en las regiones apicales lóbulos superiores, sin cambios. Leve aumento de tamaño de los quistes pulmonares de las bases. No se han agregado focos de condensación ni lesiones nodulares pulmonares. No se ha agregado derrame pleural. Corazón de tamaño normal, no se observa derrame pericárdico. Dilatación del tronco arteria pulmonar, mide 31 mm. Aorta de calibre normal. Persisten pequeñas adenopatías en mediastino, de leve mayor tamaño, p.ej., las de mayor tamaño, subaórticas aumentaron 9 a 12 mm. No se han agregado lesiones óseas destructivas.

Impresión diagnóstica:
Enfermedad pulmonar intersticial difusa fibrosante, que evidencia signos de progresión. Aumento del vidrio esmerilado bilateral, que puede estar en contexto de cuadro inflamatorio sobreagregado (exacerbación - infección) o ser parte de la progresión de la fibrosis. Leve aumento de tamaño de las adenopatías mediastínicas. Resto sin variación significativa.